Descripción de hallazgos:
Vía aérea principal central permeable. No se observan focos de condensación ni nódulos de aspecto sospechoso. Enfisema centrolobulillar y paraseptal bilateral extenso. Opacidad focal poco delimitada de 9 mm en el segmento todo el abril posterior de lóbulo superior izquierdo (imagen 35). Superficie pleural y pericárdica sin alteraciones. Corazón de tamaño normal. Grandes vasos mediastínicos de calibre y trayecto conservados. No se observan adenopatías mediastínicas ni hiliares. Esqueleto sin lesiones destructivas.

Impresión:
Examen sin evidencias de diseminación intratorácica de su patología de base. Severo enfisema pulmonar. Opacidad pulmonar focal en el lóbulo superior izquierdo de naturaleza indeterminada. Se sugiere controlar.